Tomografía computada de tórax
Descripción de hallazgos: Aorta torácica permeable. No se observa hematomas parietales ni flap de disección. Orígenes de los troncos supraaórticos permeables y de calibre conservado, con pequeña placa calcificada no significativa en el origen de la arteria subclavia izquierda. Dilatación aneurismática sacular en aorta descendente, a la altura de la vena pulmonar inferior izquierda, mide 43 x 40 mm, con una extensión craneo-caudal de 54 mm, con fina calcificación en su periferia; en su pared anterior se identifica una placa hipodensa ulcerada, la úlcera de mayor tamaño mide 16 mm de longitud y 10 mm de profundidad. El extremo distal del aneurisma se ubica a aproximadamente 6 cm del origen del tronco celíaco. El saco aneurismático contacta y comprime la pared posterior del esófago. No se observa extravasación del medio de contraste ni cambios inflamatorios perivasculares. La aorta ascendente distal y el arco aórtico también presentan placas ateromatosas parcialmente calcificadas, de superficie irregular. Tronco de la arteria pulmonar de 29 mm de diámetro. Aorta ascendente de 38 mm de diámetro. Orígenes de las arterias coronarias sin alteraciones. Corazón de tamaño normal. Aumento de grosor de las paredes del ventrículo izquierdo. Linfonodos mediastínicos de tamaño normal. Linfonodo hiliar derecho de 10 mm. Superficies pleurales y pericardio sin alteraciones. No se observa derrame pleural. Pequeña hernia hiatal por deslizamiento. Vía aérea principal permeable. No se observa focos de condensación ni nódulos pulmonares sospechosos. Moderado enfisema pulmonar paraseptal y centrolobulillar. Finas densidades lineales periféricas bibasales. Esqueleto torácico sin lesiones destructivas.
Impresión: Aneurisma sacular de aorta descendente torácica parcialmente trombosado, con placa ulcerada a este nivel. Sin evidencias de síndrome aórtico agudo. Ateromatosis aórtica y de troncos supraaórticos. Hipertrofia ventricular izquierda. Enfisema pulmonar. Pequeña hernia hiatal por deslizamiento. Adenopatía hiliar derecha, inespecífica.